Informe de TC de tórax

Hallazgos:
Dispositivo de marcapaso en región pectoral superior izquierda. Electrodo con extremo distal en No se observan defectos de llene endovasculares en el árbol arterial pulmonar que sugieran trombos. Tronco de la arteria pulmonar de 26 mm de diámetro. Relación VD/VI < 1. Ambos valores en rango normal. Trombo hipodenso, que no realza tras la administración del medio de contraste, en el tronco venoso braquiocefalico y segmento proximal de la vena yugular interna izquierda, excéntrico, de aproximadamente 46 mm de longitud y que se encuentra en relación al cable del dispositivo de marcapaso No se observan linfonodos mediastínicos aumentados de tamaño. Corazón de tamaño normal. Superficies pleurales y pericardio sin alteraciones. Árbol traqueo-bronquial principal permeable. Pulmones adecuadamente insuflados, sin imágenes de condensación ni nódulos. Esqueleto torácico sin lesiones.

Impresión diagnóstica:
Trombosis de la vena yugular interna izquierda y tronco venoso braquiocefálico. Examen sin evidencias de tromboembolismo pulmonar.